TC de tórax

Antecedentes clínicos:
Neoplasia de próstata.

Hallazgos:
Vía aérea permeable. Parénquima sin focos de condensación o nódulos sospechosos. Bandas atelectásicas subsegmentarias basales. Pleura normal. Aorta de trayecto y calibre conservado. Algunas placas de ateroma en la pared aórtica y el territorio coronario izquierdo. Arteria pulmonar de calibre conservado. Corazón normal. Linfonodos hiliares y mediastínicos de tamaño normal. Esófago distendido, de pared de grosor normal con líquido y aire en su interior. Cambios degenerativos de columna dorsal. No se observan lesiones infiltrativas. Pared torácica conservada.

Impresión:
Sin evidencia de diseminación torácica.